TC de tórax
Antecedentes: Control osteosarcoma,.
Hallazgos: Tráquea y bronquios principales permeables. Estructuras vasculares mediastínicas de trayecto y calibre normales. No se observa linfonodos mediastínicos aumentados de tamaño. Pequeño nódulo calcificado 3 mm en el segmento posterior del lóbulo superior derecho, sin cambios. No han aparecido nódulos sospechosos. Superficie pleural lisa. Corazón de tamaño normal. Pericardio fino.
Impresión: Sin hallazgos sugerentes de diseminación intratorácica de su enfermedad de base.